TC de tórax
Descripción de hallazgos: Tráquea y bronquios permeables, de calibre conservado. Parénquima pulmonar de estructura normal, sin nódulos ni focos de condensación. Opacidades lineales de aspecto atelectásico basal posterior bilateral. Grandes vasos de trayecto y calibre conservado. Placa de ateroma calcificada en la pared aórtica y en arterias coronarias. Corazón de tamaño normal. Pericardio sin alteraciones. Linfonodos hiliares y mediastínicos normales.
Impresión: Examen sin evidencias de neumonía. Arterio-esclerosis aórtica y de arterias coronarias.